Informe de TC de tórax
Descripción de hallazgos: Examen técnicamente adecuado, con buena opacificación de la arteria pulmonar y sus ramas. Defecto de llene en la rama del segmento posterior del lóbulo inferior derecho, compatible con trombo. Tronco de la arteria pulmonar de 22 mm de diámetro. Cámaras cardiacas de tamaño conservado, con relación VD/VI < 1. Grandes vasos mediastínicos sin alteraciones. Placas ateromatosas parcialmente calcificadas aórticas. No se observa linfonodos mediastínicos aumentados de tamaño. Superficies pleurales y pericardio sin alteraciones. Árbol traqueo-bronquial principal permeable. Pulmones sin imágenes de condensación ni nódulos mayores a 5 mm. Opacidad en vidrio esmerilado del segmento basal posterior del lóbulo inferior derecho. Esqueleto torácico sin lesiones.
Impresión: Tromboembolismo pulmonar de aspecto agudo segmentario posterior del lóbulo inferior derecho, sin signos de sobrecarga ventricular derecha. Foco de vidrio esmerilado basal posterior derecho, que puede corresponder a infarto - hemorragia pulmonar. Ateromatosis aórtica.